Tomografía computada de tórax

Hallazgos:
Tráquea y bronquios principales permeables, con leve a moderada cantidad de secreciones. Focos de condensación peribroncovasculares bilaterales, mayores en campo pulmonar derecho, particularmente en lóbulo superior derecho y escasos a izquierda. Derrame pleural bilateral moderado, con atelectasia - condensación en ambos lóbulos inferiores, permaneciendo algunas áreas insufladas en lóbulos inferiores y lóbulo medio. Engrosamiento intersticial pulmonar bilateral. Corazón de tamaño normal. Calcificaciones en vasos coronarios. Arteria pulmonar de calibre conservado, mide 28 mm. Aorta de calibre y trayecto normal, con placas de ateroma calcificadas, al igual que en origen de los tronco vasculares supraaórticos. . No se identifican adenopatías en mediastino. Fractura de arcos costales anteriores de la 5ª, 6ª, 7ª costilla derecha con signos de consolidación en evolución. Catéter yugular derecho con extremo distal insinuado en la confluencia yugulo subclavia. Sonda enteral cursando por esófago torácico, con extremo distal infradiafragmático.

Impresión:
Focos de condensación , con mayor compromiso del lóbulo superior derecho. Signos de congestión pulmonar. Moderado derrame pleural bilateral. Ateromatosis aortocoronaria y de vasos supraaórticos. Fractura costales derechas.